TOMOGRAFÍA COMPUTADA DE TÓRAX

HALLAZGOS:
Marcapasos bicameral en región pectoral izquierda, con electrodos en aurícula y en ventrículo derechos. Árbol traqueo-bronquial principal permeable. Pulmones adecuadamente insuflados, con múltiples focos de vidrio esmerilado y condensaciones de distribución periférica, que comprometen todos los lóbulos, con mayor compromiso a derecha. Superficies pleurales y pericardio sin alteraciones. Corazón de tamaño normal. Grandes vasos mediastínicos de trayecto y calibre normales. No se observan linfonodos mediastínicos aumentados de tamaño. Espondilosis dorsal. Secuela de fractura en 5ª, 6ª y 7ª costillas izquierdas.

IMPRESIÓN:
Hallazgos compatibles con patrón típico de neumonía por COVID 19.